TC de tórax
Hallazgos: Árbol tráqueo-bronquial principal permeable. Grandes vasos mediastínicos de trayecto y calibre normal. Opacidades nódulares en ambos ápices asociado a pequeña calcificación aislada y signos de retracción pleural. Opacidad periferica nodular del segmento apical del LSD de 15 mm. Pequeños focos de condensación y opacidades en vidrio esmerilado bilaterales en lóbulos superiores, con distribución peribronquial No se observa derrame pleural. No se observa linfonodos mediastínicos aumentados de tamaño. Corazón de tamaño normal. Calcificaciones parietales en cayado aórtico. Incidentalemente se identifica el segmento IV b lesión focal hepática, mide 12 mm de aspecto indeterminado.
Impresión: Nódulos apicales bilaterales de aspecto secuelar. Múltiples opacidades nodulares bilaterales con distribución peribronquial que puede estar en el contexto inflamatorio-infeccioso. Opacidad periférica nodular del segmento apical del LSD, se sugiere controlar.